Informe de TC de tórax

Hallazgos:
Opacificación adecuada del tronco de la arteria pulmonar, el cual mide 3 cm., no presenta defectos de llene que sugieran presencia de trombo evaluando hasta el nivel segmentario. No hay opacidades sugerentes de infarto pulmonar. Extenso compromiso pulmonar difuso caracterizado por extensas bronquiolectasias por tracción, y áreas de aumento de la densidad en vidrio esmerilado, panalización muy escasa, que se distribuyen en ambos campos predominando en la periferia, con compromiso tanto de lóbulos superiores como inferiores, hay algunas bulas subpleurales en lóbulo superior izquierdo. Adenopatía mediastínica paratraqueal inferior y en región aorto-pulmonar. La aorta torácica presenta un calibre de 2.5 cm. en el plano del anillo valvular, 4.2 cm. en los senos de Valsalva, y 3.5 cm. la aorta ascendente. El arco aórtico presenta finas calcificaciones y la aorta descendente no presenta alteraciones. Corazón es de tamaño normal, pero hay dilatación de cavidades derechas, la relación ventrículo derecho-ventrículo izquierdo es mayor a 1. En los cortes abdominales se ve un quiste renal izquierdo.

Impresión diagnóstica:
Sin evidencias de tromboembolismo pulmonar actual. Enfermedad pulmonar difusa con abundante fibrosis, más probablemente correspondiente a una UIP, menos probable NSIP fibrosa. Signos de hipertensión pulmonar y sobre carga ventrículo derecho.